TC DE TÓRAX
HALLAZGOS: Traquea y bronquios permeables, de calibre conservado. Parénquima pulmonar de estructura normal, sin focos de condensación ni nódulos sospechosos. No se observa derrame pleural. Grandes vasos del mediastino de trayecto y calibre conservado. Signos de trombosis venosa crónica de tronco venoso braquiocefálico y parte de las venas subclavia y yugular izquierda. Corazón de tamaño normal. Pericardio sin alteraciones. Linfonodo paratraqueal superior derecho aumentado de tamaño, sin cambios. No se observan lesiones óseas destructivas.
IMPRESIÓN DIAGNÓSTICA: Examen sin cambios significativos al comparar con estudio previo.